INFORME DE TC DE TÓRAX
DESCRIPCIÓN DE HALLAZGOS: Tráquea y bronquios principales permeables. Los pequeños nódulos pulmonares ubicados en el plano cisural menor derecho y el nódulo del lóbulo medio no presentan cambios de morfología ni tamaño. Ya no se observa el nódulo del lóbulo inferior derecho que había disminuido significativamente de tamaño en el estudio previo. No han aparecido otros nódulos. No se observan focos de condensación ni signos de enfermedad intersticial. Grandes vasos de configuración y calibre conservado. Corazón de tamaño normal. No se observan linfonodos hiliares o mediastínicos aumentados de tamaño.
IMPRESIÓN: Control de nódulos pulmonares sin cambios significativos.